TC de tórax

Hallazgos:
Árbol traqueo bronquial principal permeable. Nódulo de 4 mm en el segmento apico posterior del lóbulo superior izquierdo. Nódulo de 3 mm de diámetro en el segmento lingular superior. Nódulo de 4 mm de diámetro en el segmento basal lateral del lóbulo inferior izquierdo. Nódulo de 3 mm de diámetro en el segmento apical del lóbulo superior derecho. Cámaras cardiacas de tamaño normal. Calcificaciones parietales aórticas. No se observa linfonodos mediastínicos aumentados de tamaño. No se observa derrame pleural.

Impresión:
Pequeños nódulos pulmonares de naturaleza indeterminada. /addendum 6/6/2011 Addendum escrito por: Addendum: Se revisa imágenes de PIELOTAC de enero año 2011, encontrando que los nodulos descritos en segmento lingular superior y basal lateral del LII ya estaban presentes y no han variado de tamaño.